INFORME DE TC DE TÓRAX
HALLAZGOS: Adecuado contraste de arteria pulmonar y ramas principales. No se observan defectos de llene sugerentes de trombos. Tronco de la arteria pulmonar de calibre normal. Corazón de tamaño conservado, con una relación VD-VI menor a 1. Aorta torácica de calibre normal. Linfonodos mediastínicos de tamaño normal. Vía aérea principal permeable, con engrosamiento de las paredes bronquiales. Severo enfisema pulmonar centro-lobulillar y paraseptal. No se observan focos de condensación. No se observa derrame pleural ni neumotórax. Pequeña hernia hiatal por deslizamiento. Imágenes hipodensas hepáticas y renales derechas, posiblemente quistes. Aplastamiento del cuerpo vertebral D6.
IMPRESIÓN: Examen sin evidencias de tromboembolismo pulmonar. Enfisema pulmonar severo.